Hallazgos: Árbol traqueo bronquial principal permeable. Pulmones adecuadamente insuflados. No se observan focos de condensación. Nódulo sólido de 4 mm en el segmento anterior de lóbulo superior derecho. (Imagen 66). Nódulo sólido de 4 mm en el segmento superior del lóbulo inferior derecho (imagen 74). Nódulo subpleural de 2 mm en el segmento superior del lóbulo inferior izquierdo (imagen 68). Bandas atelectásicas subsegmentarias basales bilaterales. Superficies pleurales sin alteraciones. Corazón de tamaño normal. Pericardio sin alteraciones. Grandes vasos mediastínicos de trayecto y calibre conservados. No se observan linfonodos mediastinicos aumentados de tamaño. Esqueleto torácico sin lesiones. Tiroides con aumento difuso de su tamaño.
Impresión diagnóstica: Examen sin hallazgos sospechosos de TBC. Nódulos pulmonares pequeños de naturaleza indeterminada.